HALLAZGOS: Árbol traqueo-bronquial principal permeable, con engrosamiento de la pared bronquial. Vidrio esmerilado en parche de distribución peribroncovascular de predominio en lóbulos inferiores, mayor en LID, asociado a nódulos centrolobulillares en "árbol en brote" y focos de condensación. Enfisema centrolobulillar leve sin cambios. Derrame pleural bilateral mayor a izquierda asociado a atelectasias basal derecha y atelectasia-condensación izquierda. Nódulo pulmonar en segmento apical LSD de 5 mm (imagen 27) previo 12 mm. Nódulo pulmonar del segmento apico-posterior del LSI sin cambios (imagen 29) Corazón de tamaño normal. Coronarias calcificadas Aorta ascendente presenta en su emergencia prótesis aórtica valvular percutánea. Calcificaciones parietales en vasos supra-aórticos, arco aórtico, segmento descendente e intra-abdominal de la aorta. Tronco de la arteria pulmonar de 34 mm Múltiples adenopatías de hasta 15 mm cervicales inferiores, paratraqueales superiores derechas, paratraqueales inferiores izquierdas y subcarinales de hasta 11 mm Esófago con sonda enteral hasta estómago, se observa con abundante contenido en su interior. Esqueleto torácico con cambios degenerativos. Lesión esclerótica en 5° cuerpo vertebral. Lipoma intramuscular de 35 mm en región infraescapular izquierda. Nefrectomía izquierda Cálculos vesiculares.
IMPRESIÓN: Nódulo pulmonar del LSD de menor tamaño que en examen previo, de aspecto inflamatorio. Foco de condensación bilateral de predominio basal, asociado a bronquiolitis infecciosa secundario a aspiración. Derrame pleural bilateral mayor a izquierda asociado a atelectasia pasiva. Adenopatías mediastínicas. Prótesis valvular aórtica Ateromatosis aórtica y coronaria. Arteria pulmonar dilatada